HALLAZGOS:
Arbol traqueo-bronquial principal permeable. Parénquima pulmonar sin imágenes de condensación. Nódulo sólido de 5 mm subpleural basal lateral izquierdo, con aspecto de linfonodo. Nódulo calcificado de 4 mm en el segmento basal posterior del lóbulo inferior derecho, benigno. Conglomerado de adenopatías cervicales inferiores izquierdas que se extienden a la región paratraqueal superior izquierda. Adenopatía periesofágica y retrocrurales. Linfonodo paracardiaco aumentado de tamaño. Defectos de llene central de las arterias pulmonares segmentarias anterior del LSD y de los segmentos superior, basal posterior y basal medial del LID compatible con tromboembolismo pulmonar reciente. El tronco de la arteria pulmonar mide 28 mm. Corazón levemente aumentado de tamaño con relación VD/VI menor a uno. No se observa derrame pleural ni pericárdico. Lesiones óseas líticas, la más destacada en del cuerpo vertebral de D4, con destrucción casi completa de este y aumento de partes blandas. Nódulo tiroideo izquierdo de 7 mm. Pequeña hernia hiatal por deslizamiento.

IMPRESIÓN:
Signos de tromboembolismo pulmonar segmentario derecho reciente, sin signos de sobrecarga cardíaca. Adenopatías cervicales bajas y mediastínicas de aspecto metastásico. Implantes óseos secundarios. Nódulo tiroideo izquierdo. /addendum 11/20/2014 Addendum done by: BMF Addendum: En el parénquima pulmonar se observan además algunas bronquiectasias cilíndricas bibasales, las cuales se acompañan de tenues opacidades en vidrio esmerilado, lo que podría estar en contexto de una enfermedad pulmonar intersticial incipiente.